Descripción de hallazgos: Tráquea y bronquios permeables. Extensa consolidación del lóbulo inferior derecho que compromete segmento anterior, lateral y posterior. Discreto derrame pleural laminar. Grandes vasos de configuración y calibre conservado. Corazón de tamaño normal. Linfonodos hiliares derechos aumentados de tamaño de hasta 18 mm.
Impresión diagnóstica: · Hallazgos de neumonía basal derecha. · Discreto derrame pleural · Adenopatías hiliares derechas.